TC de tórax
Hallazgos: Todas las lesiones pulmonares pre existentes han disminuido de tamaño en forma significativa o han sido reemplazadas por densidades lineales de aspecto cicatricial. Bronquiectasias en el lóbulo medio y lóbulo inferior derecho. El parénquima pulmonar adyacente a las bronquiectasias presenta áreas de mayor transparencia y escasos elementos vasculares, hallazgos compatibles con fenómenos de bronquiolitis contrictiva secundaria. No se observa derrame pleural. El árbol traqueo bronquial principal se observa permeable. Los linfonodos mediastínicos aumentados de tamaño han recuperado tamaño normal. Algunos se observan hiperdensos posiblemente calcificados. Cámara cardiaca de tamaño normal. No se observa derrame pericárdico. No se observa derrame pleural.
Impresión: Bronquiectasias en lobulo medio y lobulo inferior derecho.